Hallazgos:
Árbol traqueo-bronquial principal permeable. Focos de relleno alveolar con algunas opacidades en vidrio esmerilado circundantes, en los segmentos basales del lóbulo inferior derecho, asociado a nódulos en morfología en árbol en brote y engrosamiento de las paredes bronquiales. Engrosamiento septal liso en los segmentos basales de lóbulo inferior derecho. Banda parenquimatosa en el segmento lingular superior del lóbulo superior izquierdo y opacidades reticulares subpleurales, en el segmento basal anterior del lóbulo inferior izquierdo, que persisten en las adquisiciones en decúbito. No se observa derrame pleural ni pericárdico. Corazón de tamaño normal. Grandes vasos mediastínicos de trayecto y calibre normales. Tronco de arteria pulmonar mide 28 mm en su diámetro transverso Múltiples adenopatías mediastínicas, alguna de ellas parcialmente calcificadas, en ubicación paratraqueal superior e inferior, paraaórticos, subaórticos e hiliares derechos el de mayor tamaño de hasta 17 mm en la región hiliar derecha Espondilosis dorsal multisegmentarias.

Impresión diagnóstica:
Foco de condensación en los segmentos basales del lóbulo inferior derecho, sugerente de cuadro inflamatorio - Infeccioso. Múltiples adenopatías mediastínicas, que impresionan de aspecto reactivas. Engrosamiento septal liso en el lóbulo inferior derecho, de aspecto inespecífico.